Hallazgos: Árbol traqueo-bronquial principal permeable. Enfisema paraseptal en las regiones apicales bilateralmente. No se observan focos de condensación. Pequeño nódulo de 3 mm en el segmento apical del LSD. Pequeña opacidad sub-pleural de 3 mm en el segmento posterior del lóbulo superior derecho. Linfonodos mediastínicos normales. No se observa derrame pleural ni neumotórax. Corazón de tamaño conservado. Grandes vasos mediastínicos permeables, de calibre conservado.
Impresión diagnóstica: Pequeño nódulo apical derecho de naturaleza indeterminada. Enfisema pulmonar.